Tomografía computada de tórax

Hallazgos:
Se logra adecuado contraste a nivel de arteria pulmonar y ramas segmentarias. No se observan defectos de llene sugerentes de trombos. Arteria pulmonar a nivel de la bifurcación de calibre en límite normal superior, mide 29 mm. Cámaras cardiacas de tamaño normal, sin desviación de septo y con relación VD/VI menor a 1. Moderado derrame pericárdico. Árbol tráqueo-bronquial principal permeable. Grandes vasos mediastínicos de trayecto y calibre normal. Ateromatosis aórtica y coronaria. Masa con densidad de partes blandas de 11.2 x 8 x 8.6 cm en región posterior de base pulmonar izquierda. En lóbulo medio se observa otra masa de 3 x 2.6 cm Enfisema paraseptal y centrolobulillar de predominio en lóbulos superiores. Leve derrame pleural izquierdo. Múltiples adenopatías en hilios y mediastino, la mayor de 47 mm en ventana aorto pulmonar. Incidentalmente se observan lesiones hipodensas de hasta 17 mm en lóbulo hepático izquierdo. Colelitiasis.

Impresión:
Examen negativo para tromboembolismo pulmonar. Masa pulmonar en región basal izquierda de aspecto neoplásico, asociado a masa en lóbulo medio y múltiples adenopatias mediastínicas e hiliares. Leve derrame pleural izquierdo. Enfisema paraseptal y centrolobulillar de predominio en lóbulos superiores. Moderado derrame pericárdico. Ateromatosis aórtica y coronaria. Lesiones focales hepáticas de naturaleza indeterminada. Colelitiasis.